Informe de TC de tórax
Descripción de hallazgos: Arbol traqueobronquial principal permeable. Grandes vasos mediastínicos de calibre y trayecto conservados Esófago torácico de trayecto conservado, de paredes continuas, con dos clips a nivel carinal y subcarinal. No se identifican colecciones adyacentes ni signos de neumomediastino. Leve derrame pleural bilateral. Atelectasias pasivas parciales de los lóbulos inferiores. Aumento de tamaño difuso del lóbulo tiroideo izquierdo, que se extiende al mediastino anterior y desplaza las estructuras vasculares y comprime la tráquea, de realce heterogéneo No se observan adenopatías mediastínicas Cardiomegalia moderada. Ateromatosis calcificada de aorta torácica y tronco arterial braquicefalico. HALLAZGOS: Examen sin hallazgos sugerentes de perforación esofágica. Se sugiere controlar según evolución. Gran bocio izquierdo, con extensión endotorácica y estenosis traqueal secundaria. Leve derrame pleural bilateral con atelectasias pasivas de ambos lóbulos inferiores.